Hallazgos: Válvula aórtica protésica tipo Evolute, con diámetro interno a nivel del anillo de 22 mm, impresiona bien expandida, con adecuada aposición de a las paredes en el plano anular, su extremo proximal insinuado en tracto de salida del VI. Velos protésicos escasamente visibles a este método, sin evidenciar engrosamientos , ni calcificaciones . La región sinusal muestra normal amplitud, con gruesas calcificaciones excéntricas a la prótesis que corresponden a los velos nativos calcificados, hacia el aspecto más basal de los senos de Valsalva, sin determinar obstrucción del origen de los troncos coronarios. Arterias coronarias permeables en su tercio proximal evaluable. En particular, en reconstrucciones 4D, no se logra identificar colecciones pseudoaneurismáticas. Medidas de la raíz y aorta toracoabdominal - Diámetro interno protésico: 22 mm - Aorta tubular ascendente: 38 x 37 mm. - Aorta ascendente distal: 38 x 37 mm. - Cayado aórtico: 35 x 34 mm. - Istmo aórtico: 28 x 27 mm. - Aorta descendente proximal: 37 x 36 mm. - Aorta descendente supradiafragmática: 31 x 31 mm. - Aorta en hiato aórtico: 26 x 24 mm. - Aorta abdominal suprarrenal: 27 x 25 mm. - Aorta abdominal infrarrenal: 26 x 25 mm. Aorta torácica elongada, con leve ateromatosis. No se identifican flap de disección ni hematoma murales. Tronco braquiocefálico permeable, de calibre normal. Origen independiente de la arteria carótida común izquierda en el arco aórtico. Arterias subclavia derecha con diámetro mínimo de 7,4 mm. Arteria subclavia izquierda con diámetro mínimo de 6,7 mm. Aorta abdominal con diámetro mínimo de 25 mm. Ectasia de la aorta infrarrenal que alcanza 30 x 30 mm. Arterias renales únicas para cada riñón con pequeñas placas de ateroma parcialmente calcificadas, con estenosis menor de 25%. Eje iliofemoral: Derecho: - Ilíaca común: Diámetro mínimo 13 mm - Ilíaca externa: Diámetro mínimo 8 mm - Femoral común derecha a nivel de cabeza femoral: Diámetro mínimo 11 mm Izquierdo: - Ilíaca común: Diámetro mínimo 18 mm - Femoral externa: Diámetro mínimo 10 mm - Femoral común izquierda a nivel de cabeza femoral: Diámetro mínimo de 11 mm. Marcapasos en región pectoral izquierda con electrodos en cavidades derechas. Septum interventricular mide hasta 12 mm y pared lateral del VI mide 12 mm en diástole. Diámetro sistólico del VI de 6 cm y diámetro sistólico de 4,1 cm, con fracción de eyección de 23%. Aurícula izquierda dilatada, presenta área de 35 mm2 medida en cuatro cámaras. Ateromatosis coronaria. En parénquima pulmonar no se identifican focos de condensación. Enfisema centroacinar y paraseptal leves. No se observa derrame pleural ni pericárdico. No se identifican adenopatías mediastínicas. Otros hallazgos: - Quiste renales bilaterales de hasta 77 mm a izquierda. - Pequeño quiste hepático. - Aneurisma de arteria esplénica de 28 mm de diámetro, con paredes parcialmente calcificadas, sin caambios significativos respecto a estudio previo. - Divertículos de colon sin signos de complicación - Aumento de tamaño prostático hasta 52 mm en diámetro transverso.
Impresión: Válvula aórtica protésica , sin evidencia de falta de aposicion al anillo por este método de estudio. Ateromatosis aorto coronaria e iliaca. Ejes íleo femorales de amplitud suficiente. Enfisema pulmonar leve.